TOMOGRAFÍA COMPUTADA DE TÓRAX

HALLAZGOS:
Vía aérea principal permeable. No se observan imágenes de condensación. Atelectasias subsegmentarias en el lóbulo inferior izquierdo de aspecto residual. Pequeño nódulo subpleural de 2 mm a izquierda. Grandes vasos mediastìnicos de calibre conservado. Corazón de tamaño normal. Persiste conglomerado de adenopatías supraclavicular izquierdo de 32 mm, sin variaciones de tamaño. En el mediastino superior, justo a nivel de la escotadura esternal, se identifica un linfonodo de 11 mm, que previamente medía 5 mm. Linfonodos paratraqueales superiores e inferiores izquierdos, con leve aumento de tamaño de los grupos inferiores, a modo de ejemplo, uno de ellos actualmente mide 12 mm y previamente medía 9 mm. Leve aumento de tamaño de las adenopatías paraesofágicas bilaterales, a derecha actualmente mide 22 mm (previamente 19 mm). Reservorio de quimioterapia en pared torácica anterior izquierda, con catéter con extremo en vena cava superior. Leve aumento de tamaño de la glándula tiroides, con algunos nódulos hipodensos y parcialmente calcificados en el lóbulo derecho.

IMPRESIÓN:
Control de Ca gástrico, con adenopatías supraclaviculares, cervicales inferiores y mediastínicas de leve mayor tamaño que en examen previo. Bocio nodular sin cambios.